Informe de TC de tórax

Descripción de hallazgos:
Árbol traqueo-bronquial principal permeable. Pulmones adecuadamente insuflados. No se observa imágenes de condensación. No se observa nódulos mayores a 4 mm. Banda atelectásica basal izquierda. Imágenes aisladas de enfisema centrolobulillar en ambos pulmones. No se observa derrame pleural ni pericárdico. Corazón de tamaño normal. Grandes vasos mediastínicos de calibre y trayecto normales. No se observa linfonodos mediastínicos aumentados de tamaño. No se observa lesiones óseas traumáticas ni infiltrativas. Hernias diafragmáticas posteriores bilaterales con contenido adiposo. Reservorio de quimioterapia en región pectoral derecha con extremo distal en vena cava superior. Pequeños nódulos hipodensos tiroideos derechos.

Impresión:
Examen sin hallazgos de diseminación intratorácica.